Informe de TC de tórax

Antecedentes clínicos:
Neumonía covid, TEP.

Descripción de hallazgos:
Adecuada opacificación de la arteria pulmonar y sus ramas principales, identificando pequeños defectos de llene en ramas subsegmentarias del segmento basal posterior derecho compatibles con tromboembolismo. Corazón de tamaño conservado, con normal relación de las cámaras ventriculares. Tronco de la arteria pulmonar de calibre normal, mide 23 mm. Aorta torácica de calibre conservado. Troncos vasculares supraaórticos algo elongados. Origen de la carótida común izquierda desde el tronco arterioso como variante anatómica. Dos pequeñas arterias bronquiales menores de 2 mm que nacen de la aorta descendente y otra de la arteria vertebral izquierda. Extensas imágenes de condensación y opacidades en vidrio esmerilado bilaterales que afectan a todos los lóbulos pulmonares, de distribución predominante peribroncovascular y algunas periféricas, más abundantes en lóbulos inferiores. Vía aérea central principal permeable. Tejido partes blandas adyacente a los bronquios principales desde su bifurcación, adenopatías subcarinales e hiliares bilaterales de hasta 13 mm, Linfonodo para aórtico parcialmente calcificado. Pericardio fino, sin derrame. No se aprecia derrame pleural significativo. Esqueleto torácico sin lesiones agresivas evidentes.

Impresión:
Tromboembolismo pulmonar agudo de ramas subsegmentarias del lóbulo inferior derecho, sin signos de sobrecarga ventricular derecha. Control de neumonía Covid 19 , con predominio actual de las imágenes de condensación multifocales, mayores en lóbulos inferiores. Adenopatías mediastínicas e hiliares bilaterales y tejido densidad partes blandas adyacente a los bronquios principales, que si bien también puede corresponder a adenopatías reactivas, se sugiere controlar una vez resuelto el cuadro agudo actual.